TOMOGRAFÍA COMPUTADA DE TÓRAX

HALLAZGOS:
Árbol tráqueo-bronquial principal permeable. Pulmones sin imágenes de condensación. Dos pequeños nódulos de 2 mm en segmentos anterior del lóbulo superior y superior del lóbulo inferior a izquierda (imágenes 47 y 75). No se observa derrame pleural. Grandes vasos mediastínicos de trayecto y calibre normales, con placas de ateroma parietales parcialmente calcificadas aórticas y en arterias coronarias. No se observa linfonodos mediastínicos aumentados de tamaño. Corazón de tamaño normal. Tiroides aumentada de tamaño, con nódulos hipodensos bilaterales. Esqueleto torácico sin lesiones destructivas.

IMPRESIÓN:
Pequeños nódulos pulmonares izquierdos de naturaleza indeterminada. Ateromatosis aortocoronaria. Nódulos tiroideos.